INFORME DE TC DE TÓRAX

HALLAZGOS:
Examen técnicamente limitado por escasa opacificación de la arteria pulmonar y sus ramas. En estas condiciones no se observan defectos de llene la arteria pulmonar y sus ramas principales derecha e izquierda compatibles con trombos. Tronco de la arteria pulmonar de 26 mm de diámetro. Aumento de tamaño del ventrículo derecho, con relación VD/VI > 1. Aorta ascendente aumentada de calibre, de 40mm de diámetro. Electrodos de marcapaso con sus extremos en la aurícula y ventrículo derechos. Adenopatías mediastínicas paratraqueales inferiores derechas e izquierdas y subcarinales de hasta 11mm de diámetro menor. Derrame pericardico significativo. Severo derrame pleural izquierdo con atelectasia de casi la totalidad del lóbulo inferior y subsegmentarias del superior izquierdos. Tráquea y bronquios principales permeables. No se observa imágenes de condensación ni nódulos mayores a 4mm. Nódulos suprarrenales de 12mm a derecha y 15mm a izquierda de aproximadamente 45UH

IMPRESIÓN:
Examen sin evidencias de tromboembolismo en la arteria pulmonar y sus ramas principales derecha e izquierda. Signos de sobrecarga ventricular derecha. Dilatación de la aorta ascendente. Derrame pericardico significativo. Severo derrame pleural izquierdo. Atelectasia de casi la totalidad del lóbulo inferior y subsegmentaria del lóbulo superior izquierdos. Adenopatías mediastínicas paratraqueales inferiores bilaterales y subcarinales. Nódulos suprarrenales que se sugiere estudiar dirigidamente.